HALLAZGOS: Examen técnicamente adecuado, con buena opacificación de la arteria pulmonar y sus ramas. No se observan defectos de llene en la rama de la arteria pulmonar compatibles con trombos. Tronco de la arteria pulmonar de 28 mm de diámetro. Corazón de tamaño conservado, con relación VD/VI < 1. Ateromatosis calcificada coronaria, aórtica y vasos supraaórticos. Grandes vasos mediastínicos de calibre conservado. Arco aórtico a derecha. No se observan linfonodos mediastínicos aumentados de tamaño. No se observa derrame pleural ni pericárdico. Tráquea y bronquios principales permeables. Atelectasias segmentarias y subsegmentarias del lóbulo inferior izquierdo, língula y lóbulo inferior derecho. No se observan nódulos pulmonares mayores de 5 mm. Esqueleto torácico con lesiones líticas, sin cambios significativos. Catéter venoso central derecho con extremo distal en vena cava superior. Nódulos suprarrenales izquierdo de 19 mm y derechos de 20 y 19 mm respectivamente, de naturaleza indeterminada.
IMPRESIÓN: Examen sin evidencia de tromboembolismo pulmonar. Atelectasias segmentarias y subsegmentarias en lóbulos inferiores y língula.